Informe de TC de tórax

Descripción de hallazgos:
Árbol tráqueo-bronquial principal permeable. Grandes vasos mediastínicos de trayecto y calibre normal. Disminución de volumen del lobulo inferior derecho, con densidades lineales de aspecto residual en segmentos basales y bronquiectasias cilíndricas, algunas de ellas con impactación mucosa. Pequeña bansa densa de aspecto residual en el segmento lingular inferior. No se observa derrame pleural. No se observa linfonodos mediastínicos mayores de 10 mm. Corazón de tamaño normal. Sin derrame pericardico.

Impresión diagnóstica:
Sin evidencias de extensión intratorácica de su enfermedad de base.